Hallazgos:
Árbol traqueo-bronquial principal permeable. Engrosamiento de la pared de los bronquios del lóbulo superior derecho. Masa en el lóbulo superior derecho, ha aumentado de tamaño respeto a estudio previo, actualmente de 46 x 28 mm (antes de 37 x 24 mm), han desaparecido las cavitaciones. Enfisema paraseptal leve. Masa hiliar derecha y mediastínica paratraqueal derecha, prevascular y cervical inferior derecha, que cruza la línea media rodeando la tráquea, la cara anterior del esófago y el borde derecho de la aorta, ha aumentado significativamente de tamaño respecto a examen previo (actualmente 11 cm versus 9,4 cm en el eje axial), comprime vena cava superior. Adenopatías mediastínicas pre-vasculares izquierdas, sub-carinales, sub-aorticas, para-traqueales y para-aorticas que han aumentado de tamaño respecto a examen previo, la más grande de 16 mm pre-vascular. Adenopatías cervicales han aumentado de tamaño respecto a examen previo, la más grande cervicales derechas de 16 mm. Leve aumento de tamaño de linfonodos axilares. Corazón de tamaño normal. Arteria pulmonar aumentada de diámetro de 32 mm, compresión extrínseca por masa mediastínica de la vena cava superior y venas braquicefalias, con desarrollo de circulación colateral mediastínica y de la pared torácica. La masa también invade el cayado de la vena ácigos. Resto de los grandes vasos mediastínicos de calibre y trayecto normales. Ateromatosis calcificada aórtico coronaria. Líquido laminar pleural derecho. No se observa derrame pericárdico. No se observa nódulos pulmonares en los restantes lóbulos. Compromiso osteolítico del tercio medio y distal de la clavícula izquierda y de apófisis espinosas dorsales y lumbares, presente en estudio previo Fracturas no desplazadas en la clavícula izquierda. Pequeñas costillas cervicales bilaterales.

Impresión:
Aumento de tamaño de la masa pulmonar del lóbulo superior derecho y de la masa hiliar y mediastinica. Múltiples adenopatías mediastínicas y cervicales, de mayor tamaño respecto a examen previo. Arteria pulmonar aumentada de diámetro. Compresión extrínseca de la vena cava superior, cayado de la vena ácigos y venas braquiocefálicas, venas por masa mediastinica a mayor magnitud, constituyendo un síndrome de vena cava superior. Ateromatosis aórtico-coronaria. Leve enfisema de molar. Leve derrame pleural derecho. Compromiso osteolítico vertebral y clavicular izquierdo de aspecto secundario.